Informe de TC de tórax

Hallazgos:
Árbol tráqueo-bronquial principal permeable. Grandes vasos mediastínicos de trayecto y calibre normal. Pulmones bien insuflados, sin sombras de condensación. Nódulo de 2 mm en el segmento apical del lóbulo superior derecho. Nódulo de 2 mm en el segmento anterior del lóbulo superior derecho. Nódulo de 2 mm en el segmento basal anterior del lóbulo inferior derecho. Nódulo de 1.5 mm en el segmento anteromedial del lóbulo inferior izquierdo No se observa derrame pleural. No se observa linfonodos mediastínicos aumentados de tamaño. Corazón de tamaño normal.

Impresión:
Pequeños nódulos pulmonares de naturaleza indeterminada